Informe de TC de tórax
Hallazgos: Árbol traqueo-bronquial principal permeable. Pulmones sin imágenes de condensación ni nódulos pulmonares sospechosos. Nódulo de 4 mm en el segmento medial del lóbulo medio (imagen 60). Nódulo calcificado de 3 mm el segmento basal posterior del LID (imagen 59), benigno. Nódulo de base pleural de 3 mm el segmento basal posterior del LID (imagen 68). Nódulo de base pleural de 5 mm en el segmento basal anteromedial del LII (imagen 80). Superficies pleurales y pericardio sin alteraciones. Corazón levemente aumentado de tamaño. Extensas calcificaciones en arterias coronarias y plano valvular aórtico. Aorta ascendente de 41 mm. Tronco de la arteria pulmonar de 26 mm. Ateromatosis aórtica; las placas de ateroma se distribuyen principalmente en el arco y aorta descendente. No se observa placas calcificadas en la aorta ascendente tubular. No se observa linfonodos mediastínicos aumentados de tamaño. Esqueleto torácico sin lesiones traumáticas ni infiltrativas evidentes. En imágenes de abdomen superior se observa pequeñas calcificaciones en el seno renal izquierdo, que puede corresponder a cálculos no obstructivos o ser de origen vascular.
Impresión diagnóstica: Ateromatosis aórtica y de arterias coronarias. Signos de valvulopatía aórtica. Dilatación de la aorta ascendente.